Hallazgos: Tráquea y bronquios permeables. En el parénquima pulmonar no se observan focos de condensación ni nódulos. Superficies pleurales normales. Grandes vasos de configuración y calibre conservado. Corazón de tamaño normal. Ventrículo izquierdo prominente. No se observan linfonodos hiliares o mediastínicos aumentados de tamaño.
Impresión: Examen sin hallazgos de significado patológico.